Informe de TC de tórax
Hallazgos: Árbol traqueobronquial principal permeable. No se identifican focos de condensación ni nódulos de aspecto sospechoso. Pequeñas áreas de retículo con algunos quistes subpleurales en el aspecto posterior del segmento basal posterior del lóbulo inferior derecho y basal lateral del lóbulo inferior izquierdo, con algunas bronquiolectasias por tracción. Se identifican bandas pleuroparenquimatosas en aspecto posterior del lóbulo inferior derecho y lóbulo medio. Leve engrosamiento pleural liso del aspecto posterior del lóbulo inferior derecho con calcificaciones. No se identifica derrame pleural ni pericárdico. Corazón de tamaño normal. Ateromatosis aórtica y coronaria. No se identifican linfonodos mayores 10 mm No se observan lesiones óseas de aspecto sospechoso. Nódulo hipodenso en lóbulo tiroideo derecho.
Impresión: Pequeñas áreas de retículo con quistes subpleurales y elementos de fibrosis en ambas bases, asociado a todo pleural lesiones, pueden corresponder a enfermedad pleuropulmonar por asbesto. Ateromatosis aórtica y coronaria. Nódulo en lóbulo tiroideo derecho.